TC de tórax
Descripción de hallazgos: Árbol tráqueo-bronquial principal permeable. Grandes vasos mediastínicos de trayecto y calibre normal. Pulmones bien insuflados. Se observan condensaciones bibasales, mayor a izquierda, con ocupación del lumen de los bronquios segmentarios basales del lobulo inferior izquierdo y disminución de volumen de éste. En el parenquima pulmonar adyacente se observa densidades centrolobulillares en “árbol en brote”. Nódulo calcificado de 1 mm de diámetro en segmento basal lateral del LID No se observa derrame pleural. No se observa linfonodos mediastínicos aumentados de tamaño. Corazón de tamaño normal.
Impresión: Condensaciones bibasales , compatibles con focos neumónicos.